TC DE TÓRAX
DESCRIPCIÓN DE HALLAZGOS: Árbol traqueo-bronquial principal permeable. Numerosos nódulos pulmonares con centro denso y halo en vidrio esmerilado de hasta 11 mm que comprometen ambos campos pulmonares, con distribución al azar. Extensa opacidad del LSI, con signos de componente atelectásico, observando contorno convexo a nivel de su borde posterosuperior.Hay amputación bronquial y de rama correspondiente de la arteria pulmonar a este nivel.Hay pérdida de planos grasos de clivaje en su aspecto medial , afectando el plano pericárdico y la región hiliar. No hay derrame pleural, tampoco neumotórax. Leve derrame pericárdico.Corazón de tamaño normal. Grandes vasos mediastínicos principales de trayecto y calibre normales. Adenopatías subcarinales, paratraqueales inferiores e hiliares derechas. Múltiples lesiones escleróticas en todos los cuerpos vertebrales torácicos y en esternón.
IMPRESIÓN: El hallazgo descrito en LSI sugiere corresponder a lesión neoplásica, con signos de compromiso pericárdico e hiliar.Múltiples nódulos pulmonares bilaterales asociados a lesiones escleróticas en cuerpos vertebrales y esternón, sugerentes de implantes secundarios.Adenopatías mediastínicas e hiliares derechas.